TOMOGRAFÍA COMPUTADA DE TÓRAX
Antecedentes clínicos de neumonía cavitada en control. Se dispone tomografía computada del 7 de enero del 2019 para comparar. Hallazgos. Tráquea y bronquios permeables, con abundantes secreciones. Bronquiolectasias bilaterales mayores en lóbulo inferior izquierdo sin cambios. Se ha resuelto el foco de condensación del lóbulo superior izquierdo. Persisten las lesiones condensantes retráctiles del lóbulo superior derecho y língula, bronquiectasias y cavitaciones, sin variaciones significativas. Moderado enfisema pulmonar bilateral centrolobulillar. Neumotórax tabicado superior derecho sin cambios. Persiste derrame pleural con contenido denso y engrosamiento pleural difuso izquierdo, asociado a neumotórax laminar. No se ha agregado derrame pleural derecho. Corazón de tamaño normal. Arteria pulmonar de calibre normal. Ateromatosis aortocoronaria sin cambios. Persisten adenopatías en mediastino, de hasta 16 mm paratraqueal inferior y en hilio pulmonar izquierdo de 10 mm, sin variación. No se han agregado nuevas adenopatías. No se identifican lesiones óseas destructivas. Nefrolitiasis bilateral sin variación.
IMPRESIÓN: Resolución del foco condensación del lóbulo superior izquierdo. Derrame pleural izquierdo complicado, con disminución del neumotórax. Focos parenquimatosos retráctiles cavitados en lóbulos superiores, sin variaciones. Resto del estudio sin cambios significativos.